Informe de TC de tórax
Descripción de hallazgos: Vía aérea principal permeable. No se observa focos de condensación. Opacidades lineales asociadas a discreto engrosamiento pleural y bronquiolectasias en el segmento apicoposterior de lóbulo superior izquierdo, de aspecto residual. Nódulo completamente calcificado en el lóbulo medio, con algunos fenómeno de retracción del parénquima adyacente, de aspecto cicatricial. No se observa nódulos pulmonares mayores de 4 mm. Imagen quística pulmonar de 13 mm en el lóbulo inferior derecho, inespecífica. No se observa derrame pleural. Aumento de calibre de la aorta ascendente hasta 43 mm. Restantes grandes vasos del mediastino calibre conservado. Extensas placas de ateroma parcialmente calcificadas parietales aórticas y en troncos supraaórticos, los que se encuentran elongados. Corazón de tamaño normal. No se observa derrame pericárdico. Calcificaciones coronarias. Linfonodos mediastínicos de tamaño normal. Tiroides algo heterogénea. Marcapasos en tejido adiposo subcutáneo pectoral izquierdo con electrodos con extremo distales en aurícula y ventrículo derechos. Pequeña hernia hiatal por deslizamiento. Esqueleto torácico sin lesiones destructivas.
Impresión: Sin evidencias de diseminación secundaria. Dilatación de aorta ascendente. Ateromatosis aortocoronaria y de troncos supraaórticos. Pequeña hernia hiatal.